TC de tórax
Antecedentes: Neoplasia de colon etapa III. Quimioterapia. Se compara con tomografía de septiembre de 2018.
Hallazgos: Persiste tenue opacidad nodular en vidrio esmerilado en la región apical derecha sin variaciones. Han aparecido dos pequeños nódulos en el lóbulo inferior derecho de 5 mm, asociado opacidades lineales irregulares y vidrio esmerilado adyacente, posiblemente de origen inflamatorio. El resto de los hallazgos pulmonares no presentan cambios. No se observa derrame pleural. Corazón y grandes vasos sin cambios. Linfonodos hiliares sin mediastínicos de tamaño normal. No se identifican adenopatías parietales. Vía venosa en vena cava superior. Estructura ósea sin lesiones destructivas o infiltrativas.
Impresión diagnóstica: Aparición de pequeños nódulos pulmonares basales derechos, posiblemente de origen inflamatorio. Resto del estudio sin cambios.